TOMOGRAFÍA COMPUTADA DE TÓRAX
HALLAZGOS: Árbol traqueo-bronquial principal permeable. Engrosamiento leve de las paredes bronquiales. Algunas bronquioloectasias aisladas. No se observa imágenes de condensación. Moderado enfisema pulmonar bilateral, de predominio centrolobulillar, y de distribución en lóbulos superiores y segmentos superiores de lóbulos inferiores. Algunas bulas apicales subpleurales bilaterales. Superficies pleural y pericárdica sin alteraciones. Corazón de tamaño normal. Grandes vasos mediastínicos de calibre y trayecto normales. Ateromatosis aórtica calcificada. No se observa linfonodos mediastínicos aumentados de tamaño. Esqueleto torácico sin lesiones destructivas ni infiltrativas. Nódulo mamario derecho de 8 mm.
IMPRESIÓN: Moderado enfisema pulmonar. Ateromatosis aórtica.